TC de tórax

Descripción de hallazgos:
Pulmones sin imágenes de condensación ni nódulos. No se observa derrame pleural. Corazón y grandes vasos sin cambios. Aterosclerosis aórtica. No se observa linfonodos mediastínicos aumentados de tamaño. Lesión de aspecto lítico en el tercio medio de cuarta costilla derecha sin cambios significativos. Fractura de sexta costilla derecha con cambios reparativos. Lesión de aspecto lítico, con bordes escleróticos en cuerpo vertebral de T9 y L1. Tenue lesión lítica en la base de la apófisis espinosa de T8 que no era evidente en estudio anterior.